TC DE TÓRAX
HALLAZGOS: Examen técnicamente adecuado, con buena opacificación de la arteria pulmonar y sus ramas. No se observan defectos de llene en el árbol arterial pulmonar compatibles con trombos. Tronco de la arteria pulmonar de 21 mm de diámetro. Cámaras cardiacas de tamaño conservado, con relación VD/VI < 1. Grandes vasos mediastínicos sin alteraciones. Mínima ateromatosis cálcica de la aorta y arterias coronarias. Aorta de calibre conservado sin imágenes sugerentes de flap de disección ni úlceras penetrantes Linfonodos mediastínicos aumentados de tamaño de los más prominentes en situación paratraqueal derecha de hasta 13 mm en su eje mayor. Focos de relleno alveolar que delimitan condensaciones en el ápice izquierdo, pericisurales derecho y del segmento basal posterior derecho de distribución periférica, algunos de ellos de base pleural y conexión con el árbol vascular, asociados a discretas imagenes de vidrio esmerilado adyacentes. En ambas bases pulmonares también son visibles focos no confluentes de relleno alveolar y mínimo derrame pleural izquierdo. Enfisema paraseptal y centro acinar de moderada cuantía. No se visualiza neumotórax. Esqueleto torácico sin lesiones infiltrativas
IMPRESIÓN: Examen sin evidencias de tromboembolismo pulmonar. Focos de relleno alveolar de distribución bilateral y periférica que impresionan en contexto inflamatorio - Infeccioso. Derrame pleural leve e izquierda. Enfisema paraseptal y centroacinar moderado.